TOMOGRAFÍA COMPUTADA DE TÓRAX
DESCRIPCIÓN DE HALLAZGOS: Vía aérea principal permeable. No han aparecido focos de condensación. Persisten sin cambios las opacidades en banda y otras en vidrio esmerilado periféricas algo nodulares y mal definidas. En particular la de mayor tamaño del lóbulo superior derecho, no muestra cambios significativos. Leve enfisema pulmonar paraseptal y trazas de centroacinar. Superficies pleurales sin alteraciones. Corazón de tamaño normal. Tenues calcificaciones coronarias. No se observa derrame pericárdico. Estabilidad de la oclusión completa de 21 mm de longitud del segmento proximal de la arteria subclavia izquierda, sin cambios. Existe adecuado contraste del segmento distal de la subclavia y arteria vertebral izquierdas, posiblemente por flujo retrógrado. Placas de ateroma parcialmente calcificadas parietales aórticas. No se observa adenopatías mediastínicas. Linfonodos calcificados en el hilio derecho y paraesofágico. No se aprecian lesiones óseas de carácter agresivo.
IMPRESIÓN: Estabilidad de las opacidades en banda y nodulares en vidrio esmerilado bilaterales. Resto sin cambios.